Informe de TC de tórax
Hallazgos: Se obtiene una adecuada opacificación de la arteria pulmonar y sus ramas. No se observan defectos de llene endovasculares en el árbol arterial pulmonar compatibles con trombos. Tronco de la arteria pulmonar de 25 mm de diámetro. Relación VD/VI mayor a 1. Aorta de calibre normal. Ateromatosis calcica de arterias coronarias y en arco aórtico. Existe drenaje venoso pulmonar anómalo a vena cava superior de las venas pulmonares del lóbulo superior derecho. No se observan linfonodos mediastínicos aumentados de tamaño. Cardiomegalia, con crecimiento de la aurícula derecha. Puentes coronarios. Árbol traqueo-bronquial principal permeable. Pulmones bien insuflados. Leve engrosamiento del intersticio axial y septal, asociado a vidrio esmerilado de predominio en lóbulos inferiores. Foco de condensación atelectásica en LII, asociado a moderado derrame pleural ipsilateral. No se observan nódulos. No se observan signos de neumotórax. Dehiscencia de suturas de esternotomía.
Impresión diagnóstica: Examen sin evidencias de tromboembolismo pulmonar. Drenaje venoso pulmonar anómalo parcial derecho. Signos de congestión pulmonar. Moderado derrame pleural izquierdo. Cardiomegalia, con signos de crecimiento de cavidades derechas. Ateromatosis calcica de las arterias coronarias y del arco aórtico.